Tomografía computada de tórax

Hallazgos:
Examen técnicamente adecuado, con buena opacificación de la arteria pulmonar y sus ramas. Defectos de llene central de arteria lobar media y segmentarias basales posteriores derechas, compatibles tromboembolismo pulmonar agudo. Cámaras cardiacas de tamaño conservado, con relación VD/VI < 1. Sin derrame pericárdico. Tronco de la arteria pulmonar de 27 mm de diámetro. Resto de los grandes vasos mediastínicos de trayecto y calibre normales. No se observan linfonodos mediastínicos aumentados de tamaño. Vía aérea central permeable. Pulmones adecuadamente insuflados, con múltiples focos de condensación en todos los lóbulos pulmonares de predominio periférico y focos de vidrio esmerilado aislados. Se identifican algunas bulas apicales a derecha de hasta 13 mm. Esqueleto torácico sin lesiones de aspecto agresivo.

Impresión:
Tromboembolismo pulmonar agudo sin signos de sobrecarga ventricular. Neumonía multifocal con patrón altamente sugerentes de COVID-19. Bulas apicales a derecha.